TC de tórax
Hallazgos: Neumonía, sospecha de covid 19, sospecha de tromboembolismo pulmonar. Hallazgos. Adecuado contraste de la arteria pulmonar y sus ramas, no se observan defectos de llenado que sugieran trombos. Tronco de la arteria pulmonar de calibre normal, mide 29 mm. Aorta permeable y de calibre normal. Corazón de tamaño normal, no se observa derrame pericárdico. Tampoco derrame pleural. Linfonodos hiliares derechos, paraesofágicos derechos y del ligamento pulmonar de hasta 11 mm. Vía aérea principal permeable, secreciones en el lumen de la tráquea y bronquios principales. Divertículo traqueal posterolateral derecho. Condensaciones periféricas bilaterales, algunas en banda, que comprometen todos los lóbulos, mayores en las bases, se acompañan de leve vidrio esmerilado periférico en los lóbulos superiores. Sin lesiones óseas de carácter agresivo. Focos escleróticos en cuerpos vertebrales dorsales bajos, compatibles con focos de enostosis. Hernia hiatal por deslizamiento.
Impresión diagnóstica: Sin evidencia de tromboembolismo pulmonar. Neumonía multifocal con patrón altamente sugerente de covid 19. Hernia hiatal. Adenopatías hiliares derechas y mediastínicas.